Informe de TC de tórax

Hallazgos:
Árbol traqueo-bronquial principal permeable. Secreciones a nivel de la tráquea. Engrosamiento de las paredes bronquiales. Retículo periférico con leve engrosamiento septal y algunas bronquiolectasias por tracción, mayor de la base derecha, de leve mayor cuantía. Moderado enfisema centrolobulillar y paraseptal, de mayor cuantía que en estudio previo. Han aparecido nódulos pulmonares sólidos bilaterales de distribución aleatoria, el de mayor tamaño mide 10 mm en segmento apical del lóbulo superior derecho. No se observa focos de condensación. Leve derrame pleural bilateral, de leve mayor cuantía. Engrosamiento focal de la pleura con calcificaciones en el segmento anterior del lóbulo superior izquierdo. No se observa derrame pericárdico. Corazón de tamaño normal. Calcificación del anillo mitral. Ateromatosis cálcica coronaria. Grandes vasos mediastínicos de trayecto y calibre normales. Calcificación del plano valvular aórtico. Placas parcialmente calcificadas en arco aórtico y aorta descendente, algunas ulceradas en el arco aórtico. Placas calcificadas en vasos supraaórticos. No se observa linfonodos mediastínicos mayores de 10 mm. Esqueleto torácico sin lesiones traumáticas ni destructivas. Hidronefrosis derecha moderada, con disminución de la captación del contraste parenquimatoso.

Impresión diagnóstica:
Nódulos pulmonares bilaterales, no visibles en estudio previo, de naturaleza indeterminada. Entre las posibilidades diagnósticas, considerar colagenopatía versus implantes secundarios. Leve derrame pleural bilateral. Enfermedad pulmonar intersticial, con elementos de fibrosis, con leve progresión. Moderado enfisema pulmonar. Ateromatosis aorto-coronaria y de vasos supraaórticos. Hidronefrosis y signos de nefropatía a derecha.